INFORME DE TC DE TÓRAX
HALLAZGOS: Estudio realizado en tomógrafo computado de 128 canales, con gatillado electrocardiográfico en la raíz de la aorta torácica y adquisición en fase angiográfica. Se obtienen imágenes de calidad diagnóstica. Raíz de la aorta Válvula aórtica de velos engrosados y severamente calcificados, de morfología tricuspíde. Calcificación anular leve protuyente en 2 mm. Calcificaciones en el anillo y plano valvular mitral. Medidas de la Raíz Aórtica: Diámetro del anillo Área del anillo Perímetro del anillo Senos de Valsalva Unión sinotubular Aorta ascendente Aorta abdominal diámetro máximo Aorta abdominal diámetro mínimo 25 x 23 mm 4,3 cm2 7, 4 cm 32 x 34 x 33 mm 28 mm 35 mm 20 mm 15 mm Distancia del ostium del tronco izquierdo al anillo: 12 mm. Distancia del ostium de la CD al anillo: 16 mm. Angulación para mejor proyección de trabajo: Oblicua anterior derecha 6°, craneal 8°. Aorta torácica De calibre normal, con mínima ateromatosis calcificada en su porción descendente. Medidas aproximadas: Aorta ascendente máximo 33 mm, arco aórtico 27 mm, aorta torácica descendente 23 mm y a nivel del diafragma 24 mm. Troncos vasculares supraaórticos de origen convencional, permeables, con pequeñas placas calcificadas en la bifurcación del tronco arterial braquicefálico y origen de la arteria subclavia izquierda. Arterias coronarias de origen convencional, dominancia izquierda, se aprecian ateromatosis con predominio placas calcificadas, y una lesión posiblemente significativa en DA proximal. Aorta abdominal Presenta placas ateromatosas calcificadas, sin determinar estenosis significativa. No se identifican placas de aspecto vulnerable. Placas parietales calcificadas en el origen del tronco celíaco y arteria mesentérica superior, sin determinar estenosis significativa. Resto de las ramas viscerales (arteria mesentérica inferior y arterias renales) se encuentran permeables, sin placas ateromatosas. Medidas aproximadas de la aorta suprarrenal 20 mm (máximo) y aorta infrarrenal 15 mm (mínimo). Accesos ilíacos y femorales: Pequeñas placas ateromatosas parcialmente calcificadas, sin determinar una estenosis significativa. DERECHA Diámetro (mm) Calcificación Tortuosidad IZQUIERDA Diámetro (mm) Calcificación Tortuosidad Ilíaca común 10,4 Ausente Mínima Ilíaca común 11 Ausente Mínima Ilíaca externa 7,9 Ausente Mínima Ilíaca externa 7,9 Ausente Mínima Femoral común 7,8 Ausente Mínima Femoral común 7,8 Ausente Mínima Otros hallazgos. Quiste renales bilaterales de aspecto simple, el de mayor tamaño se ubica a derecha y mide 6,4 cm de diámetro mayor. Hernia umbilical, que en tejido adiposo, sin signos de complicación. Espondilosis dorsal.
IMPRESIÓN: Hipertrofia del VI. Ateromatosis aortoilíaca leve, accesos ilíaco femorales de amplitud suficiente. Enfermedad ateromatosa coronaria, placa posiblemente significativa en DA.